TC DE TÓRAX

DESCRIPCIÓN DE HALLAZGOS:
Árbol traqueo-bronquial principal permeable. Pulmones adecuadamente insuflados, sin imágenes de condensación. Se identifican múltiples pequeños nódulo pulmonar bilaterales los más grande de ellos son: Nódulo sólido de de 6 mm de diámetro en el segmento anterior del lóbulo superior derecho (imagen 114). Nódulo sólido de 4 mm de diámetro en el segmento medial del lóbulo medio (imagen 197) Nódulos sólidos de 5 mm en el segmento basal lateral del lóbulo inferior izquierdo (imagen 252) y el segmento lingular inferior (imagen 203) y nódulos sólidos de 4 mm de diámetro en el segmento lateral del lóbulo medio (imagen 217). No se identifican otros nódulos pulmonares mayores de 4 mm de diámetro. Nódulo sólido de 5 mm de diámetro pericisural y subpleural en el segmento anterior del lóbulo superior derecho, sugerente de linfonodo (imagen 156). Trazas enfisema centrolobulillar. No se identifican derrame pleural. Escaso derrame pericárdico. Corazón de tamaño normal. Grandes vasos mediastínicos de trayecto y calibre normales. Tronco la arteria pulmonar 28 mm de diámetro. No se observan linfonodos mediastínicos aumentados de tamaño. Esqueleto torácico sin lesiones traumáticas ni destructivas.

IMPRESIÓN:
Múltiples pequeños nódulos pulmonares sólidos bilaterales de distribución aleatoria, indeterminados. Trazas de enfisema centrolobulillar. Leve derrame pericárdico.